TOMOGRAFÍA COMPUTADA DE TÓRAX
HALLAZGOS: Estudio limitado por artefacto de movimiento respiratorio e hipoinsuflación. Cánula de traqueostomía bien posicionada. Tráquea distal y bronquios principales permeables. Opacidades periféricas y atelectasias subsegmentarias en el aspecto posterior de ambos campos pulmonares. Algunas opacidades en vidrio esmerilado y engrosamiento septal, de aspecto congestivo. No se observan nódulos pulmonares mayores de 6 mm. Leve enfisema centroacinar de predominio en lóbulos superiores. Leve derrame pleural bilateral, a derecha con componente intracisural. Pericardio fino, sin derrame. Cardiomegalia con marcado crecimiento de ambas aurículas. Tenues calcificaciones en CD. Aorta torácica de calibre normal, con algunas calcificaciones en el arco y aorta descendente. Tronco de la arteria pulmonar mide 27 mm. No identifico linfonodos mediastínicos mayores de 10 mm. Esqueleto torácico sin lesiones agresivas. Sonda enteral cursando por esófago, con extremo distal infradiafragmático. Vías venosas centrales de inserción periférica a derecha e izquierda, con extremo distal se vena cava superior. Trombo parcial hipodenso en vena yugular derecha con extensión hasta la confluencia yugulo- subclavia.
IMPRESIÓN DIAGNÓSTICA: Derrame pleural bilateral leve, con atelectasias bilaterales subsegmentarias. Cardiomegalia con dilatación biauricular y signos de congestión pulmonar. Leve enfisema pulmonar. Ateromatosis aortocoronaria. Trombosis parcial de la vena yugular derecha.